TC DE TÓRAX
Antecedentes clínicos de Ca testicular seminomatoso en seguimiento. Se dispone de tomografía previa del 25 de abril del 2018 para comparar. Hallazgos. Tráquea y bronquios de calibre normal, permeables. Atelectasia subsegmentaria basal posterior del lóbulo inferior izquierdo. No se observan nódulos pulmonares sospechosos. Pequeño nódulo inespecífico de 3 mm en el lóbulo superior derecho (imagen 61), sin cambios. No hay evidencias de derrame pleural. Corazón de tamaño normal. Arteria pulmonar de calibre conservado. Aorta de calibre y trayecto normales. Troncos vasculares supraaórticos de calibres normales. No se han agregado adenopatías en mediastino. Persisten nódulo tiroideo derecho de 8 mm. Discreta hernia hiatal por deslizamiento. No se identifican lesiones óseas destructivas.
IMPRESIÓN: Examen sin evidencia diseminación al tórax. No hay variación significativa respecto del control previo.